TC DE TÓRAX

DESCRIPCIÓN DE HALLAZGOS:
Árbol traqueo-bronquial principal permeable. Leve dilatación bronquiolar periférica. Pulmones adecuadamente insuflados, sin imágenes de condensación. Enfisema centrolobulillar leve. Dos nódulos sólidos en el segmento anterior del LSD, uno de 6 mm y otro de 4 mm. Nódulo sólido redondeado de 6 mm, en segmento superior del LID. Pequeño nódulo de menos de 2 mm calcificado en el ápice derecho, benigno. Finas bandas atelectásicas basales posteriores bilaterales. Superficies pleurales y pericardio sin alteraciones. Corazón de tamaño normal. Calcificaciones coronarias. Grandes vasos mediastínicos de trayecto normal. Dilatación del arco aórtico distal, mide hasta 40 mm. Placas parietales de ateroma calcificadas aórticas. Linfonodo de 6 mm paracardíaco izquierdo, inespecífico. Pequeña hernia de Morgagni. Espondilosis dorsal. No se observa lesiones óseas destructivas ni infiltrativas.

IMPRESIÓN:
Pequeños nódulos pulmonares derechos, de naturaleza indeterminada, se sugieren controlar en 3-6 meses. Enfisema centrolobulillar leve. Dilatación del arco aórtico distal. Ateromatosis aórtica y coronaria.